Informe de TC de tórax
Descripción de hallazgos: TVP en estudio. Hallazgos. Adecuado contraste de la arteria pulmonar y sus ramas, no se identificaron defectos de llenado que sugieran trombos. Tronco arterial pulmonar dilatado, mide 31 mm. Corazón de tamaño normal, no se observa derrame pericárdico. Aorta de calibre normal, con algunas placas de ateroma parietales, así como en los troncos supraaórticos, con compromiso menor de 50% en el origen de la arteria subclavia izquierda. No se observaron adenopatías ni derrame pleural. Vía aérea principal permeable. No se observa focos de condensación ni nódulos pulmonares de carácter sospechoso. Sin lesiones óseas de carácter agresivo.
Impresión: Sin evidencias de tromboembolismo pulmonar. Leve dilatación de la arteria pulmonar. Ateromatosis aórtica.